Tomografía computada de tórax

Hallazgos:
Se logra adecuado contraste a nivel de arteria pulmonar y ramas segmentarias. No se observan defectos de llene sugerentes de trombos. Arteria pulmonar a nivel de la bifurcación de calibre normal. Cámaras cardiacas de tamaño normal, sin desviación de septo y con relación VD/VI menor a 1. Árbol tráqueo-bronquial principal permeable. Grandes vasos mediastínicos de trayecto y calibre normal. Ateromatosis cálcica aortocoronaria. Pulmones hipoinsuflados sin imágenes de condensación ni nódulos sospechosos. Atelectasias subsegmentarias bibasales. No se observa derrame pleural. No hay linfonodos mediastínicos aumentados de tamaño. Nódulo tiroideo derecho hipodenso de 25 mm. Lesión hepatica izquierda de aspecto quístico de 24 mm. Colelitiasis.

Impresión:
Examen negativo para tromboembolismo pulmonar. Ateromatosis cálcica aortocoronaria. Nódulo tiroideo derecho. Lesión hepatica izquierda de aspecto quístico. Colelitiasis.